Informe de TC de tórax

Hallazgos:
Árbol tráqueo bronquial principal permeable. No se observa focos de condensación ni nódulos de carácter sospechoso. Superficies pleurales y pericardio sin alteraciones. Corazón de tamaño normal. Grandes vasos mediastínicos de trayecto y calibre normales. El tronco de la arteria pulmonar mide 27 mm. La adenopatía paraesofágica izquierda ha aumentado de tamaño, ahora mide a aproximadamente 26 x 22 mm en el plano axial (imagen 152, serie 2), en la tomografía anterior medía 15 mm. No han aparecido otras adenopatías. Tejído tímico en el espacio prevascular, sin cambios. Esqueleto sin lesiones destructivas evidentes.

Impresión:
Aumento de tamaño de la adenopatía paraesofágica izquierda. Resto del estudio sin cambios.